HALLAZGOS:
Árbol traqueo-bronquial principal permeable. Nódulo de 5 mm en el segmento basal lateral del lóbulo inferior derecho (imagen 199), sin cambios. Persisten nodulillos calcificados de predominio periférico y en las bases pulmonares, mayor a derecha, que pueden estar en el contexto de osificación pulmonar dendriforme. Algunas bandas parenquimatosa de aspecto cicatricial bibasal. Superficies pleurales y pericardio sin alteraciones. Corazón de tamaño normal. Calcificaciones coronarias. Grandes vasos mediastínicos de trayecto y calibre normales, permeables. Ateromatosis cálcica aórtica y de vasos supra aórticos. Reservorio de quimioterapia en pared toráxica superior derecha, con leve enfisema de partes blandas adyacentes. Catéter con extremo distal en vena cava superior. No se observan linfonodos mediastínicos aumentados de tamaño. Esqueleto torácico sin lesiones traumáticas ni infiltrativas evidentes.

IMPRESIÓN:
Nódulo en lóbulo inferior derecho, de aspecto inespecífico, sin cambios.